Hallazgos: Vía aérea principal permeable. Opacidades en vidrio esmerilado en lóbulos inferiores predominantemente centrolobulillares, algunas confluentes, asociadas a focos de condensación periféricos en los segmentos basales posterior y lateral del lóbulo inferior izquierdo y en menor medida en el segmento basal posterior del lóbulo inferior derecho. No se observa nódulos sospechosos ni derrame pleural. Grandes vasos mediastínicos permeables y de calibre conservado. Corazón de tamaño normal, no se observa derrame pericárdico. Catéter central derecho con extremo distal en vena cava superior. Adenopatías supraclaviculares, cervicales inferiores, mediastínicas, hiliares y axilares, las de mayor tamaño en región subcarinal de 16 mm. También se observa adenopatías de la vena mamaria interna izquierda y retroperitoneales. No se identifica lesiones óseas de carácter agresivo.
Impresión diagnóstica: Focos de vidrio esmerilado y de condensación en los lóbulos inferiores, mayores a izquierda, de aspecto inflamatorio - infeccioso. Adenopatías multicompartimentales torácicas y abdominales, que pueden estar en contexto de un síndrome linfoproliferativo.